TC de tórax
Descripción de hallazgos: Masa pulmonar en el aspecto posterior del segmento superior del lóbulo inferior derecho. La lesión descrita presenta contornos irregulares, algo lobulados, realce heterogéneo y centro hipodenso, contacta la superficie pleural y en control actual mide 49 x 30 x 32 mm sus diámetros transverso, anteroposterior y longitudinal respectivamente, de menor tamaño con respecto estudio previo disponible. Asocia engrosamiento de los septos adyacentes y áreas de opacidad en vidrio esmerilado hacia su aspecto más caudal. En ambos campos pulmonares se han agregado opacidades nodulares en vidrio esmerilado mal definidas y pequeños focos de condensación de bordes irregulares. Aumento del retículo periférico subpleural asociado a vidrio esmerilado en ambos campos pulmonares, con mayor compromiso de los segmentos posteriores de ambos lóbulos inferiores y del aspecto anterior de ambos lóbulos superiores. Incidentalmente se identifican defectos de llene en ramas de la arteria pulmonar para el lóbulo inferior izquierdo, con extensión hacia ramas segmentarias del segmento ápico posterior del lóbulo superior izquierdo, língula y segmento lateral del lóbulo inferior izquierdo. En particular se observan dos imágenes de condensación de mayor tamaño en el segmento apicoposterior de lóbulo superior izquierdo y en el segmento medial del lóbulo medio, ambas distales a un vaso que muestra signos de trombosis. Dilatación del tronco de la arteria pulmonar. Árbol traqueo-bronquial principal permeable. Bronquiectasias en lóbulo inferior derecho. Granuloma calcificado en lóbulo superior derecho de 4 mm. Derrame laminar derecho. No se observa derrame pleural izquierdo. Pericardio sin alteraciones. Corazón de tamaño normal. Relación VD) VI menor de 1. Extensas calcificaciones en el plano del anillo mitral. Placas ateromatosas en aorta torácica, porción sinusal y en origen de ambas arterias subclavias. Adenopatías paratraqueal inferior derecha de 10 mm, en espacio prevascular de 8 mm, sin cambios significativos. Adenopatía subcarinal de mayor tamaño, actualmente mide 19 mm. Esqueleto torácico sin lesiones infiltrativas evidentes.
Impresión: Masa pulmonar derecha de aspecto neoplásico, que ha disminuido de tamaño respecto a estudio previo., sin embargo se han agregado algunas opacidades nodulares y pequeños focos de condensación bilaterales irregulares que pueden corresponder a progresión de su neoplasia de base. Tromboembolismo pulmonar de la rama para el lóbulo inferior izquierdo y de ramas segmentarias bilaterales, identificando al menos dos focos de condensación en LSD y LM, que pueden corresponder a pequeños infartos pulmonares. Adenopatías mediastínicas, con aumento de tamaño de una adenopatía subcarinal. Dilatación del tronco de la arteria pulmonar que traduce signos de hipertensión pulmonar. Mínimo derrame pleural derecho. Ateromatosis aórtica y de vasos supraaórticos. Esclerosis cálcica del anillo mitral. Resto del estudio sin cambios significativos.